Hallazgos: Examen técnicamente adecuado, con buena opacificación de la arteria pulmonar y sus ramas. Se observan defectos de llene centrales, compatibles con trombos en la rama para el segmento anterior del lóbulo superior izquierdo, en la rama para el segmento apical del lóbulo superior derecho y en la rama lobar del lóbulo inferior derecho, con extensión a la rama para el segmento superior del mismo lóbulo. Tronco de la arteria pulmonar de 30 mm de diámetro (sobre el límite normal alto). Cámaras cardiacas de tamaño conservado, con relación VD/VI < 1. Grandes vasos mediastínicos sin alteraciones. No se observan linfonodos mediastínicos aumentados de tamaño. Superficies pleurales y pericardio sin alteraciones. Árbol traqueo-bronquial principal permeable. Pulmones adecuadamente insuflados, sin imágenes de condensación ni nódulos. Esqueleto torácico sin lesiones traumáticas ni infiltrativas evidentes. La tiroides presenta un nódulo tenuemente hipodenso en el lóbulo izquierdo de aproximadamente 9 mm.
Impresión: Tromboembolismo pulmonar bilateral multisegmentario, según lo descrito. Leve aumento del diámetro del tronco de la arteria pulmonar. Nódulo tiroideo izquierdo. NOTA: se informa de los hallazgos en forma verbal al